Tomografía computada de tórax
Hallazgos: Tráquea y bronquios permeables. Engrosamiento bronquial bilateral leve. No se observan focos de condensación, signos inflamatorios ni nódulos pulmonares sospechosos. Superficies pleurales normales, sin derrame. Grandes vasos del mediastino de trayecto y calibre conservado. Corazón de tamaño normal. Linfonodos hiliares y mediastínicas normales. No se observan lesiones óseas.
Impresión: Signos inflamatorios bronquiales.